Antecedentes clínicos de Ca de colon en control. Se dispone de tomografía computada previa del 11 de julio del 2017 para comparar. Hallazgos. Tráquea y bronquios de calibre normal, permeables. No se han agregado lesiones nodulares pulmonares ni áreas de condensación. Rebordes pleurales lisos. Corazón de tamaño normal. Arteria pulmonar de calibre normal. Aorta de calibre y trayecto normales, con placas de ateroma calcificadas en el cayado. Arteria subclavia derecha aberrante como variante de la normalidad con trayecto retro esofágico. Vena cava superior permeables. No se identifican áreas de adenopatías en mediastino. Leve hernia del hiato por deslizamiento, sin cambios. Pared del tórax conservada. No se han agregado lesiones óseas destructivas. Leves cambios degenerativos de la columna dorsal. Artefactos de flujo en vena yugular externa derecha. Glándula tiroides con nódulo hipodenso en el lóbulo tiroideo derecho de 28 mm .

Impresión:
Control Ca de colon. Examen sin evidencias de compromiso metastásico por su enfermedad base. Nódulo tiroideo derecho sin cambios significativos. Resto examen sin variación.